TC de tórax
Hallazgos: Árbol tráqueo-bronquial principal permeable. Grandes vasos mediastínicos de trayecto normal. Aumento del calibre del tronco de la arteria pulmonar, el que llega a medir 33 mm a nivel de la bifurcación. Ateromatosis calcica de la aorta y coronaria izquierda. Pulmones bien insuflados, sin imágenes de condensación. Enfisema pulmonar centroacinar y paraseptal. Granulomas calcificados bilaterales. El nódulo del LSI no presenta cambios. Se observan cuatro nódulos no presentes en estudio previo: Nódulo en el segmento basal posterior del LII, de 8.5 mm. Nódulo de 3 mm en el segmento basal anterior del LID. Nódulo de 5 mm en el segmento basal medial del LID. Nódulo de 4 mm en la língula. No se observa derrame pleural. Se observa linfonodos mediastínicos calcificados, de tamaño conservado. Corazón de tamaño normal. En abdomen bajo se identifican signos de daño hepático crónico. Vesícula biliar pequeña, con cálculos en su interior.
Impresión: Enfisema pulmonar Nódulos pulmonares de naturaleza indeterminada, no presentes en estudio. Se sugiere control. Aumento de calibre del tronco de la pulmonar. Signos de daño hepático crónico e hipertensión portal.